TC DE TÓRAX

HALLAZGOS:
Los pequeños nódulos pulmonares visibles en tomografía de enero no presentan variaciones al comparar con este examen. No hay aparecido otros nódulos. Granulomas calcificados en ambos pulmones. Opacidad de aspecto cicatricial en el lóbulo superior derecho. Enfisema paraseptal y centrolobulillar. Tráquea y bronquios principales permeables y de calibre conservado. En el mediastino los linfonodos visualizados presentan similar tamaño y estructura que los presentes en examen de enero. No observo linfonodos mayores de 10 mm. de diámetro. Ateromatosis aórtica. Corazón de tamaño normal.

IMPRESIÓN:
Examen sin cambios significativo al comparar con examen de enero del 2010.